Tomografía computada de tórax
Hallazgos: Se obtiene contraste adecuado de la arteria pulmonar. Defectos de llene parciales en ramas segmentarias basales del lóbulo inferior derecho. La relación ventrículo derecho - ventrículo izquierdo es menor a 1. Bandas atelectásicas en ambos lóbulos inferiores. Árbol traqueo bronquial principal permeable. Pequeño foco de condensación en el segmento apical del lóbulo superior derecho. Calcificaciones parietales aórticas. Calcificaciones en arterias coronarias.
Impresión diagnóstica: Tromboembolismo pulmonar segmentario sin signos de sobre carga del ventrículo derecho. Ateromatosis cálcica aórtica y coronaria. Foco de condensación en el lóbulo superior derecho y bandas atelectásicas basales bilaterales.